TC de tórax
Descripción de hallazgos: Árbol traqueo-bronquial principal permeable. No se identifican imágenes de condensación. No se observan nódulos pulmonares de carácter sospechoso mayores de 5 mm. Superficie pleural y pericardio sin alteraciones. Mínima cantidad líquido pericárdico. Grandes vasos mediastínicos de calibre y trayecto conservados. Placas ateromatosas parcialmente calcificadas en aorta y en vasos supraaórticos. Corazón de tamaño normal. Calcificaciones en vasos coronarios, con stent en DA. No se observan linfonodos mediastínicos, axilares ni hiliares mayores de 10 mm. Esqueleto torácico sin lesiones de aspecto destructivo evidentes.
Impresión: Estudio sin evidencias de diseminación torácica de primario conocido. Ateromatosis aórtica y de vasos supraaórticos. Enfermedad ateromatosa de vasos coronarios.